Hallazgos:
Examen técnicamente adecuado, con buena opacificación de la arteria pulmonar y sus ramas. No se observa defectos de llene en el árbol arterial pulmonar compatibles con trombos. El tronco de la arteria pulmonar mide 27 mm de diámetro. Cámaras cardiacas de tamaño conservado, con relación VD/VI < 1. Calcificaciones en vasos coronarios. Grandes vasos mediastínicos de trayecto y calibre conservado. Ateromatosis mixta aórtica y de vasos supraaórticos. Adenopatías paratraqueales inferiores e hiliares bilaterales de hasta 15 mm. Superficies pleurales y pericardio sin alteraciones. Arbol traqueo-bronquial principal permeable. Extensas opacidades en vidrio esmerilado, de distribución predominantemente periférica y con compromiso de todos los lóbulos pulmonares y focos de condensación en el segmento posterior del LSD, apicoposterior del LSI, superior y basal posterior del LID. Algunas bandas parenquimatosas subpleurales en lóbulo inferior izquierdo. Nódulo sólido de 8 mm en el lóbulo medio (imagen 218) y otro de 7mm en el segmento basal lateral del lóbulo inferior izquierdo (imagen 248). Enfisema paraseptal apical bilatera leve. Esqueleto torácico sin lesiones de aspecto agresivo. Sonda de derivación peritoneal con trayecto a través de la pared torácica anterior. Disminución difusa de la densidad hepática.

Impresión diagnóstica:
Examen sin evidencia de tromboembolismo pulmonar. Hallazgos altamente sugerentes de neumonía COVID 19. Adenopatías hiliares y mediastínicas, posiblemente reactivas. Nódulos sólidos del lóbulo medio e inferior izquierdo, indeterminados. Enfisema paraseptal leve. Ateromatosis aorto-coronaria y de vasos supraaórticos. Esteatosis hepática.